Informe de TC de tórax

Hallazgos:
Árbol traqueo bronquial principal permeables. Parénquima pulmonar sin imágenes de condensación. Pequeños nódulos en relación a banda atelectásica subsegmentaria en el lóbulo inferior izquierdo, de similar tamaño respecto a examen previo. Pequeña opacidad en el lóbulo medio sin cambios respecto a examen previo. Pequeño nódulo calcificado de 3 mm en el lóbulo medio, benigno. Mínimo enfisema pulmonar centrolobulillar. Linfonodo mediastínico aumentado de tamaño, el mayor subaórtico que mide 11 mm, sin cambios respecto a examen previo. Corazón de tamaño conservado. Pericardio sin alteraciones. Vasos mediastínicos de trayecto y calibre conservado. Calcificaciones parietales aórticas y coronarias. No se observa derrame pleural. Esqueleto torácico sin evidencias de lesión destructiva. Vía venosa con extremo distal en vena cava superior.

Impresión:
Nódulos pulmonares de aspecto indeterminado, sin cambios respecto a examen previo. Adenopatía mediastinicas estables. Ateromatosis aorto coronaria.